Descripción de hallazgos: Tráquea y bronquios de calibre normal, permeables. Bandas atelectásicas subsegmentaria en ambas bases pulmonares, mayores en língula y ambos lóbulos inferiores. Leve derrame pleural izquierdo. No se identifican áreas de condensación ni lesiones nodulares pulmonares. Quiste pulmonar aislado de 8 mm en el lóbulo inferior izquierdo. Corazón de tamaño normal, Arteria pulmonar de 27 mm. Aorta de calibre y trayecto normales. Tronco vasculares supraaórticos calibres conservados. Adenopatía paraaórtica de 10 mm y ganglios paratraqueales derechos levemente aumentados de tamaño. Adenopatías cervicales inferiores izquierdas de hasta 10 mm. en el eje menor Esófago no dilatado. Linfonodos axilares derechos de 10 mm, de carácter inespecífico Pared del tórax sin lesiones. No se identifican lesiones óseas. Cambios degenerativos dorsales.
Impresión: Bandas atelectásicas subsegmentarias bibasales. Leve derrame pleural izquierdo. Adenopatías mediastínicas y cervicales inferiores izquierdas.